Tomografía computada de tórax

Hallazgos:
Árbol tráqueo-bronquial principal permeable. Grandes vasos mediastínicos de trayecto y calibre normal. Clips quirúrgicos en sitio operatorio. Aumento de densidad en mediastíno anterior, compatible con cambios postquirúrgicos. No se observa linfonodos mediastínicos aumentados de tamaño. Bandas atelectásicas en lóbulos superior derecho, medio e inferior derecho. Pequeño foco de condensación lobulillar en el lobulo superior derecho. Pequeños nódulos pulmonares sin cambios en su tamaño. No se observa derrame pleural. Corazón de tamaño normal. No se observa derrame pericárdico.

Impresión:
Pequeños nodulos pulmonares bilaterales, estables en tamaño.